Informe de TC de tórax
Descripción de hallazgos: Tubo traqueal bien situado. Parénquima pulmonar de estructura normal, sin focos de condensación. Opacidades nodulares centro lobulillares en vidrio esmerilado en el segmento superior del lóbulo inferior izquierdo. Bandas atelectásicas basales, subsegmentarias. No se observa derrame pleural. Grandes vasos del mediastino de trayecto y calibre conservado. Corazón de tamaño normal. Pericardio con leve cantidad de líquido. Linfonodos hiliares y mediastínicos de tamaño normal. Sonda enteral avanzada al abdomen.
Impresión: Opacidades centro - lobulillares izquierdas inespecíficas, de aspecto inflamatorio. Leve derrame pericárdico.